Informe de TC de tórax

Hallazgos:
Árbol traqueo-bronquial principal permeable. Enfermedad pulmonar difusa caracterizada por vidrio esmerilado bilateral de distribución en parche, con áreas de retículo, bronquiectasias y bronquiolectasias por tracción, con afectación de predominio periférico, sin un claro gradiente apico-basal. No se observan áreas de panalización. No se observan focos de condensación. Dos nódulos de 3 y 4 mm en los segmentos anterior del lóbulo superior derecho y medial del lóbulo medio. Superficies pleurales y pericardio sin alteraciones. Corazón de tamaño normal. Ateromatosis coronaria. Calcificaciones en el plano valvular mitral. Grandes vasos mediastínicos de trayecto y calibre normales. Ateromatosis cálcica de la aorta y troncos supraaórticos. Linfonodo paratraqueal inferior derecho de hasta 11 mm. Fractura por aplastamiento con acuñamiento anterior del cuerpo vertebral de T5. No se observan otras lesiones toráxicos traumáticas ni sustitutivas.

Impresión diagnóstica:
Enfermedad pulmonar difusa con elementos de fibrosis con patrón inconsistente con UIP. Pequeños nódulos pulmonares derechos de naturaleza indeterminada. Adenopatía mediastínica, de aspecto inespecífico. Ateromatosis aorto-coronaria. Fractura por aplastamiento del cuerpo vertebral de T5.